TC de tórax
Hallazgos: Se aprecia un artefacto metálico por prótesis humeral izquierda. Árbol traqueo bronquial principal permeable. Pulmones adecuadamente insuflados, sin imágenes de condensación. Pequeño nódulo en el segmento basal anteromedial, mide 3 mm. (imagen 105), sin cambios al comparar con examen previo. Superficies pleurales y pericardio sin alteraciones. Corazón de tamaño normal. Grandes vasos mediastínicos de trayecto y calibre normales. No se observa linfonodos mediastínicos aumentados de tamaño. No se observa lesiones óseas traumáticas o destructivas. Atrofia muscular izquierda.
Impresión diagnóstica: Examen sin cambios respecto a estudio previo.